Antecedentes:
Disnea en estudio. Observación de recidiva de derrame pleural. Antecedente enfermedad asociada IgG4. Se dispone estudio previo del 5-2-19 comparar.

Hallazgos:
Vía aérea principal permeable. No se observa imágenes de condensación pulmonar ni nódulos pulmonares mayores de 5 mm de diámetro. El hidroneumotórax organizado derecho con loulación anterior ha disminuido significativamente de cuantía respecto a estudio previo, predominando el componente líquido, la pleura presenta engrosamiento liso y realce a este lado, aunque algo menor. Leve derrame pleural izquierdo, algo mayor que en estudio previo. Atelectasias en banda basales derechas y atelectasia de morfología redondeada en el lóbulo superior de este lado. Corazón con aumento tamaño de ambas aurículas y morfología tubular de ambos ventrículos, similar al estudio previo. Mínimo derrame pericardico, de menor cuantía que previo . Grandes vasos mediastínicos de trayecto habitual. Tronco arterial pulmonar mide 30 mm de diámetro. Los linfonodos mediastinicos, de la cadena mamaria interna derecha, intercostales derechos y cervicales bajos han disminuido de tamaño, siendo actualmente el más grande de 14 mm supraclavicular derecho. Esqueleto torácico sin lesiones óseas traumáticas ni destructivas. Se ha resuelto el enfisema de partes blandas derecho. En los cortes abdominales visibles destaca lesión hipodensa hepática del segmento VII de 15 mm de diámetro, sin cambios.

Impresión diagnóstica:
Hidroneumotórax loculado derecho que ha disminuido de tamaño respecto a previo. Mínimo derrame pericárdico de menor cuantía que en estudio previo. Las adenopatías mediastínicas y cervicales inferiores han disminuido de tamaño.